Informe de TC de tórax

Descripción de hallazgos:
Arbol tráqueo-bronquial principal permeable. No se observa focos de condensación. Pequeño nódulo calcificado en el segmento basal posterior del lóbulo inferior izquierdo (imagen 266). No se observa derrame pleural ni neumotórax. Corazón de tamaño normal. No se observa derrame pericárdico. Vena cava superior izquierda que se conecta con las venas de drenaje del lóbulo superior izquierdo, y a través de la vena pulmonar superior izquierda también con la aurícula izquierda, con aspecto de una vena levocardinal. No se observa linfonodos hiliares ni mediastínicos aumentados de tamaño. Esqueleto torácico sin lesiones óseas traumáticas ni desviadas.

Impresión:
Sin evidencia de diseminación torácica. Vena levocardinal, que puede determinar algún grado de shunt de derecha a izquierda.